INFORME DE TC DE TÓRAX

HALLAZGOS:
Árbol traqueo-bronquial principal permeable Pulmones adecuadamente insuflados, no se observa imágenes de condensación. Atelectasias subsegmentarias bibasales Nódulos pulmonares bilaterales de similar tamaño y aspecto en relación a examen previo, el mayor de ellos mide 12 mm de bordes parcialmente definidos con septos engrosados ubicado en el segmento basal posterior del LID (imagen 98). No han aparecidos nuevos nódulos pulmonares Superficie pleurales y pericardio sin alteraciones Corazón de tamaño normal. Grandes vasos mediastínicos de calibre y trayecto conservado. Placas de ateroma calcificadas aórticas y supraaorticas. Filtro de vena cava inferior. No se observa linfonodos mediastínicos aumentados de tamaño Esqueleto torácico sin lesiones infiltrativas ni traumáticas evidentes. Hernia de Bochdalek derecha con contenido adiposo. Hernia hiatal por deslizamiento Catéter venoso central con reservorio subcutáneo en hemitórax derecho superior, con extremo insinuado en aurícula derecha.

IMPRESIÓN:
Nódulos pulmonares bilaterales sin cambios de tamaño respecto a examen previo Hernia hiatal. Ateromatosis aórtica y de troncos supraaórticos.